Tomografía computada de tórax

Antecedentes clínicos:
Etapificación cáncer gástrico. Confirmación por biopsia.

Hallazgos:
Vía aérea central principal permeable, con algunas secreciones en bronquio fuente izquierdo. Engrosamiento bronquial difuso, mayor hacia las bases pulmonares. Bronquiectasia quística aislada en segmento basal posterior del lóbulo inferior izquierdo. Enfisema pulmonar centroacinar sustancial y paraseptal moderado que predominan en lóbulos superiores, con algunas bullas apicales de hasta 24 mm. No se identifican focos de condensación. Nódulo sólido de contornos algo lobulados en el segmento basal posterior del lóbulo inferior derecho de 15 mm. Dilatación del tronco arterial pulmonar, mide 33 mm a nivel de la bifurcación. Aorta torácica de calibre normal, con placas ateromatosas parcialmente calcificadas en todos sus segmentos, mayores en arco y aorta descendente. También se definen algunas placas ateromatosas en vasos supraaórticos. No se observa derrame pleural ni pericárdico. Pequeño defecto diafragmático en el aspecto postero basal derecho (Bochdalek). Corazón con signos de dilatación ventricular izquierda y calcificaciones parietales en el plano valvular aórtico. Calcificaciones en vasos coronarios. Adenopatías paratraqueal inferior derecha de 11 mm y otra hiliar derecha de 10 mm. Esqueleto torácico sin lesiones infiltrativas evidentes.

Impresión diagnóstica:
Nódulo pulmonar derecho de aspecto sospechoso. Pequeñas adenopatías hiliar y paratraqueal inferior derechas, indeterminadas. Extenso enfisema pulmonar. Bronquiectasia quística en base izquierda. Dilatación del tronco de la arteria pulmonar, que puede reflejar hipertensión pulmonar. Calcificaciones en plano valvular aórtico y signos de crecimiento ventricular izquierdo. Ateromatosis aórtica - coronaria y de vasos supraaórticos.